Tomografía computada de tórax

Descripción de hallazgos:
Examen técnicamente adecuado, con buena opacificación de la arteria pulmonar y sus ramas. No se observan defectos de llene en el árbol arterial pulmonar compatibles con trombos. Tronco de la arteria pulmonar de 25 mm de diámetro. Cámaras cardiacas de tamaño conservado, con relación VD/VI < 1. Grandes vasos mediastínicos sin alteraciones. Conglomerado de adenopatías para esofágicas de hasta 15mm. Adenopatía retrocrural de 8 mm y mediastínica superior izquierda paratraqueal de 12 mm Superficies pleurales y pericardio sin alteraciones. Árbol traqueo-bronquial principal permeable. Campos pulmonares sin imágenes de condensación ni nódulos. Atelectasia subsegmentaria basal izquierda y lingular. Esqueleto torácico sin lesiones.

Impresión:
Examen sin evidencias de tromboembolismo pulmonar. Adenopatías paraesofáicas, paratraqueal superior izquierda y retrocrural.